INFORME DE TC DE TÓRAX

DESCRIPCIÓN DE HALLAZGOS:
Árbol traqueo-bronquial principal permeable. Pulmones adecuadamente insuflados, sin imágenes de condensación. Nódulo sólido ubicado en el segmento apical del lóbulo superior derecho, mide 4 mm (imagen 110), no visualizado en estudio previo. Dos nódulos calcificados, uno en el segmento superior del lóbulo inferior derecho de 5 mm (imagen 306), y otro en el segmento superior del lóbulo inferior derecho de 4 mm (imagen 235), sin cambios. Bula paraepicárdica en segmento inferior de la língula, mide 41 mm, sin cambios. Superficies pleurales y pericardio sin alteraciones. Corazón de tamaño normal. Grandes vasos mediastínicos de trayecto y calibre normales. No se observan linfonodos mediastínicos aumentados de tamaño. No se observan lesiones óseas infiltrativas. Cambios degenerativos de la columna dorsal. Tiroides levemente aumentada de volumen. Sutura metálica en curvatura mayor gástrica.

IMPRESIÓN:
Pequeño nódulo sólido derecho inespecífico. Bula en segmento inferior lingular.